TC de tórax

Hallazgos:
Tráquea y bronquios principales permeables y de calibre normal. En el parénquima pulmonar no se observan nódulos ni signos de compromiso intersticiales. Superficies pleurales normales. Grandes vasos y corazón de tamaño y configuración conservada. No se observan linfonodos hiliares o mediastínicos aumentados de tamaño.

Impresión diagnóstica:
Examen sin evidencias de diseminación secundaria intratorácica.